TOMOGRAFÍA COMPUTADA DE TÓRAX

DESCRIPCIÓN DE HALLAZGOS:
Contraste subóptimo de la arteria pulmonar y sus ramas. En estas condiciones persisten las imágenes de trombos en ramas segmentarias y subsegmentarias bilaterales ya conocidas. No se han agregado nuevas imágenes de trombos significativos. Dilatación de la arteria pulmonar hasta 40 mm y aumento de tamaño de las cámaras cardíacas derechas, sin cambios. No se observa derrame pericárdico. Mínimo derrame pleural bilateral. Lóbulos inferiores mejor insuflados aunque persisten las atelectasias bibasales, con discreto aumento de tamaño de la consolidación de aspecto atelectásico de los segmentos basales del lóbulo inferior izquierdo. Estabilidad en el tamaño y características de los focos de condensación ya conocidos. Cánula traqueal aproximadamente a 53 mm de la carina. Vías venosas centrales yugular izquierda, epicutánea derecha y yugular derecha con extremos distales en vena cava superior.

IMPRESIÓN:
Tromboembolismo pulmonar segmentario y subsegmentario bilateral, que no ha variado significativamente. Estabilidad de los focos de condensación ya conocidos. El resto del examen no muestra nuevos hallazgos relevantes que consignar.